TOMOGRAFÍA COMPUTADA DE TÓRAX
HALLAZGOS: Discontinuidad extensa de la pared menbranosa traqueal en su aspecto posterolateral derecho de aproximadamente 46 mm en el eje craneocaudal, con extremo distal del tubo de traqueostomía insinuado en la cavitación paramediastínica del lóbulo superior derecho y no hacia el lumen traqueal, encontrándose este último desplazado hacia anterior. Leve cantidad de burbujas de gas en el mediastino superior rodeando la vía aérea, no identificando colecciones. Engrosamiento difuso de la pared cartilaginosa de la tráquea, de aspecto inflamatorio. Ocupación por secreciones de algunos bronquios segmentarios basales. Aumento significativo de los focos de condensación bilaterales de predominio en lóbulos superiores mayor a izquierda y língula, así como de las áreas de opacidad en vidrio esmerilado y de las opacidades nodulares centrolobulillares. En control actual el tubo de drenaje pleural se ha reposicionado en espacio pleural del tercio medio del hemitórax derecho, con extremo distal en contacto con la pared anterolateral. Disminución significativa del neumotórax derecho, siendo actualmente laminar en región anterior y apical. Leve derrame pleural bilateral, de menor cuantía, con resolución parcial de las atelectasias de los segmentos basales y consecuente reexpansión pulmonar parcial. Grandes vasos mediastínicos de calibre y trayecto normales. Tronco de la arteria pulmonar de calibre normal, no identificando defectos de llene en sus ramas compatibles con trombos. Corazón de tamaño normal. Persiste moderado derrame pericárdico. Catéter venoso central derecho insinuado en la aurícula derecha, sin cambios posición. No se observan linfonodos mediastínicos mayores de 10mm. Sonda enteral avanzada a estómago, con sobredistensión gástrica, asociado a distensión difusa del esófago contenido aéreo, demostrando una fístula traqueoesofágica proximal (a nivel de T4) de unos 3 mm.
IMPRESIÓN: Interrupción de la pared traqueal en su aspecto postero lateral derecho y comunicación con la cavitación paramediastínica del lóbulo superior derecho. Fístula traqueoesofágica. Significativo aumento de los focos de condensación bilaterales, de predominio en lóbulos superiores mayor izquierda y língula Disminución del neumotórax derecho, actualmente lámina, con reexpansión parcial de los segmentos basales. Leve derrame pleural bilateral, y pericardico.